Tomografía computada de tórax
Hallazgos: Vía aérea central principal permeable. Secreciones traqueobronquiales. Engrosamiento difuso bilateral de los bronquios y escasas imágenes de impactación mucosa en lóbulo superior derecho y língula. No se observan imágenes de condensación. Atelectasias en língula inferior y segmento medial del lóbulo medio. Nódulo sólido de 2 mm en el segmento anterior del LSD, inespecífico (imagen 117). No se observa derrame pleural. Pequeño defecto pleural postero medial derecho, con contenido adiposo, sin signos de complicación (hernia de Bochdalek). Pericardio fino, sin derrame. Corazón de tamaño normal. Calcificaciones en vasos coronarios. Grandes vasos mediastínicos de trayecto y calibre normales. No se observa linfonodos mediastínicos aumentados de tamaño. No se aprecia lesiones óseas traumáticas ni destructivas en esqueleto torácico. Nódulo tiroideo izquierdo, hipodenso de 15 mm. En segmentos visibles del abdomen se observa aumento de atenuación del tejido adiposo entorno a algunas estructuras vasculares arteriales del mesenterio.
Impresión: Algunos signos inflamatorios de la vía respiratoria. Ateromatosis de vasos coronarios. Nódulo tiroideo izquierdo. Signos de paniculitis mesentérica.